Informe de TC de tórax
Hallazgos: Árbol traqueo-bronquial principal permeable. Pulmones sin imágenes de condensación. Nódulo pulmonar espiculado con broncograma aéreo, en segmento basal posterior del LII, de17 x 8 mm, de menor tamaño que en examen previo (medía 19 x 13 mm). El nódulo previamente descrito en segmento apicoposterior del lóbulo superior izquierdo mide 4 mm (medía 7 mm). Superficies pleurales y pericardio sin alteraciones. Corazón de tamaño normal. Grandes vasos mediastínicos de trayecto y calibre normales. Como variante anatómica, la arteria vertebral derecha es de menor calibre que su contralateral. No se observan linfonodos mediastínicos aumentados de tamaño. Esqueleto torácico sin lesiones destructivas.
Impresión diagnóstica: Nódulos pulmonares izquierdos de menor tamaño que en examen previo.